Informe de TC de tórax
Hallazgos: Árbol traqueo bronquial principal permeable, con algunos pequeños traqueoceles. Leve engrosamiento difuso de las paredes bronquiales. Pulmones sin imágenes de condensación. Nódulo pulmonar sólido, de forma redondeada, de bordes regulares de 7 mm ubicado en segmento lateral de lóbulo medio (imagen 188), que en estudio anterior medía 5 mm. Otro pequeño nódulo en el segmento basal lateral del lóbulo inferior derecho de 5 mm (223) sin variaciones. Pequeños nódulos calcificados bilaterales benignos. Moderado a confluente enfisema centrolobulillar y leve enfisema paraseptal. Bandas atelectásicas basales derechas. No se observa derrame pleural. Superficies pleurales y pericardio sin lesiones. Corazón de tamaño normal, aumento de grosor de las paredes del VI, excepto en la región apical lateral, donde el músculo está adelgazado. Calcificación del anillo mitral y de los velos de la válvula aórtica. Grandes vasos mediastínicos de trayecto habitual. Leve dilatación de la raíz aórtica y de la aorta ascendente, esta última mide 41 mm. El tronco de la arteria pulmonar mide 24 mm. Placas con calcificaciones en aorta ascendente, arco aórtico, aorta descendente y vasos supraórticos. Adenopatias retrocrurales bilaterales de hasta 8 mm. No se observa lesiones infiltrativas en esqueleto torácico. Secuelas de fracturas costales a derecha.
Impresión diagnóstica: Aumento de tamaño un nódulo pulmonar del lóbulo medio. Adenopatías retrocrurales. Moderado enfisema pulmonar. Ateromatosis aortica y de vasos supraórticos. Dilatación de raíz aórtica y aorta ascendente. Signos de hipertrofia ventricular izquierda, con posible secuela infarto apical lateral.